TC de tórax
Hallazgos: Árbol tráqueo-bronquial principal permeable. Se obtuvo buena representación del tronco y las ramas de la arteria pulmonar. No se observan defectos de llenado sugerentes de trombos. Calibre del tronco de la arteria pulmonar alcanza 2,9 cm. Corazón de tamaño aumentado. Reflujo a suprahepaticas, sugerente de disfuncion derecha. Ateromatosis calcica en cayado aortico. La relación entre el diámetro del ventrículo derecho y el ventrículo izquierdo es menor a 1. No se observa derrame pericárdico. Moderado derrame pleural bilateral, con condensación atelectásica. El calibre de las arterias bronquiales se encuentra dentro de lo normal. No se observa linfonodos mediastínicos aumentados de tamaño. Sonda intraesofágica. Tubos de drenaje a nivel epigástrico.
Impresión diagnóstica: Examen negativo para TEP. Moderado derrame pleural bilateral asociado a condensación atelectásica. Signos de hipertensión pulmonar. Aumento de tamaño cardiaco.